TC de tórax
Hallazgos: Árbol traqueobronquial principal permeable. No se observa imágenes de condensación ni nódulos sospechosos. Leve derrame pleural derecho, sin realce de las hojas pleurales. No se observa derrame pericárdico. Corazón de tamaño normal. Grandes vasos mediastínicos de trayecto y calibre normales. No se observa linfonodos mediastínicos aumentados de tamaño. Esqueleto torácico sin lesiones traumáticas ni infiltrativas.
Impresión: Leve derrame pleural derecho.